Hallazgos: Árbol traqueo-bronquial principal permeable. Pequeñas opacidades en vidrio esmerilado, de predominio peribroncovascular, una de ellas de morfología algo redondeada, comprometen todos los lóbulos pulmonares. No se observan focos de condensación. Enfisema centrilobular leve. Superficies pleurales y pericardio sin alteraciones. Corazón de tamaño normal. Grandes vasos mediastínicos de trayecto y calibre normales. No se observan linfonodos mediastínicos mayores de 10 mm. Esqueleto torácico sin lesiones de aspecto agresivo.
Impresión: Focos de vidrio esmerilado de probable etiología inflamatoria - infecciosa, de aspecto indeterminado para neumonía por COVID 19, por lo que se debe considerar este y otros diagnósticos diferenciales. Enfisema pulmonar.